TC DE TÓRAX

HALLAZGOS:
Tráquea y bronquios principales permeables. Ascenso del hemidiafragma derecho en la región anterior. Pulmones poco insuflados, con atelectasias bibasales. No observo nódulos ni masas pulmonares. No se observa derrame pleural. Corazón de tamaño normal. Leve derrame pericárdico, sin cambios al comparar con estudio previo. Aorta torácica de calibre normal. Arteria pulmonar aumentada de calibre, mide 32 mm. No hay adenopatías mediastínicas, hiliares ni supraclaviculares. Aumento del tamaño de la tiroides en el lado izquierdo, mayor que en examen previo. Espondilosis dorsal.

IMPRESIÓN:
Aumento de calibre de la arteria pulmonar Derrame pericárdico leve, sin cambios. Bocio nodular izquierdo con extensión intratorácica. Elevación del hemidiafragma derecho, estable.